Tomografía computada de tórax
Hallazgos: Tráquea y bronquios principales permeables, de calibre normal. Extensos focos de vidrio esmerilado con engrosamiento de los septon intralobulillares, que determina patrón en empedrado y con distribución difusa, que compromete todos los lóbulos,. Tambien se observan algunos focos de relleno alveolar de predominio peribronquial y periférico No hay derrame pleural ni neumotórax. No se observa linfonodos mediastínicos mayores de 10 mm. Corazón de tamaño normal. Sin derrame pericárdico. Grandes vasos mediastínicos de trayecto y calibre normal. Pequeñas placas parietales calcificadas en aorta. Esqueleto torácico sin lesiones infiltrativas ni traumáticas evidentes. Pequeña hernia hiatal por deslizamiento.
Impresión: Hallazgos descritos son considerados indeterminados para neumopatía covid19.